TC de tórax

Hallazgos:
Se obtiene contraste adecuado de la arteria pulmonar y sus ramas. El tronco de la arteria pulmonar se observa de calibre en el límite normal superior. No observo defectos de llene sugerentes de trombos hasta ramas segmentarias. Se observa derrame pleural bilateral, de mayor cuantía a derecha. Fenómenos de atelectasia pasiva en el parénquima pulmonar adyacente al derrame. En el segmento lateral del lóbulo medio se observa una pequeña condensación periférica triangular ya presente en tomografias computadas previas y sin modificaciones con respecto a dichos exámenes. Persisten los focos parchados de atenuación en vidrio esmerilado. El árbol traqueo bronquial principal se observa permeable. IMRPESION TOMOGRAFICA: Examen negativo para tromboembolismo pulmonar.